TC DE TÓRAX

DESCRIPCIÓN DE HALLAZGOS:
Vía aérea central permeable. Leve engrosamiento de las paredes bronquiales. Múltiples nódulos en vidrio esmerilado centrolobulillares de predominio en lóbulos superiores, mayor a derecha, ya visibles en estudio previo. Moderado derrame pleural izquierdo con componente cisural, que determina atelectasia pasiva de gran parte del lóbulo inferior y subsegmentaria inferior de la língula. Leve derrame pleural derecho. Dilatación del VI. Calcificaciones coronarias. Moderado derrame pericárdico con realce de las hojas, de hasta 27 mm de grosor en el receso aórtico superior. Grandes vasos mediastínicos de trayecto y calibre normales. Placas de ateroma cálcicas en arco aórtico, aorta descendente y troncos supraaórticos. Múltiples adenopatías mediastínicas prevasculares y paratraqueales superiores e inferiores de hasta 12 mm y paracardíacos de hasta 8 mm. Esófago con leve asimetría del grosor parietal inferior. Lesión exofítica de 67 mm en el polo inferior renal derecho, quística. Pequeña lesión osteoblástica en el aspecto lateral del quinto arco costal izquierdo, inespecífica.

IMPRESIÓN:
Moderado derrame pericárdico con signos de pericarditis Múltiples adenopatías mediastínicas. Moderado derrame pleural izquierdo y mínimo derecho. Dilatación del VI. Ateromatosis aortocoronaria.